ANTECEDENTES: Cáncer de recto operada en febrero 2020. Cuenta con tomografía de enero 2020.
HALLAZGOS: Vía aérea principal permeable. No se observa condensaciones. Densidades lineales de aspecto residual en el LSI y LII. Nódulos calcificados en lóbulo superior izquierdo. No se observan nódulos sospechosos. Superficies pleurales y pericárdicas sin alteraciones. Corazón de tamaño normal. Grandes vasos mediastínicos permeables y de calibre conservado. Algunas placas de ateroma no calcificadas parietales aórticas. No se observan linfonodos hiliares ni mediastínicos aumentados de tamaño. No se observan lesiones óseas destructivas. Hernia hiatal por deslizamiento de mayor tamaño que estudio comparativo. Esófago dilatado con contenido líquido. Dilatación de las estructuras venosas que rodean el esófago distal.
IMPRESIÓN: Sin evidencia de diseminación torácica. Hernia hiatal. Várices periesofágicas. Ateromatosis aórtica.